Tomografía computada de tórax

Descripción de hallazgos:
Tubo traqueal bien situado. Secreciones bronquiales. Leve a moderado derrame pleural bilateral, simétrico asociado a atelectasia y condensación en los lóbulos inferiores, mayor en el lado izquierdo. En el resto del parénquima pulmonar no se observan focos de condensación. Leve neumotórax derecho. Leve engrosamiento bronquial bilateral. Grandes vasos mediastínicos de trayecto y calibre conservado. No se observan defectos de llene del territorio vascular pulmonar que sugieran tromboembolismo. El tronco de la arteria pulmonar es de calibre normal, mide 25 mm. Corazón de tamaño normal, sin signos sugerentes de sobrecarga ventricular derecha. Pericardio sin alteraciones. Linfonodos hiliares y mediastínicos de tamaño normal. Cambios postquirúrgicos de cirugía y re-vascularización miocárdica. Suturas metálicas esternales. Sonda enteral avanzada al abdomen.

Impresión diagnóstica:
Derrame pleural bilateral leve a moderado. Leve neumotórax derecho. Condensación y atelectasia en los lóbulos inferiores asociado al derrame. Leve engrosamiento bronquial bilateral que pudiera estar en el contexto de edema intersticial.